TOMOGRAFÍA COMPUTADA DE TÓRAX
HALLAZGOS: Árbol tráqueo-bronquial principal permeable. Grandes vasos mediastínicos de trayecto normal. Arteria pulmonar aumentada de calibre, mide 35 mm a nivel del tronco. Extensa ateromatosis aórtica, de vasos supraaórticos y arterias coronarias. Pulmones bien insuflados, sin imágenes de condensación. Nódulo subsólido (atenuación en vidrio esmerilado) de 9 mm de diámetro en el segmento basal posterior del lóbulo inferior izquierdo. Escasas densidades reticulares y bronquiolectasias por tracción en los segmentos basales y posteriores de ambos lóbulos inferiores. Algunas densidades lineales de aspecto atelectásico en segmentos anterior y lingular del LSI. No se observa derrame pleural. No se observa linfonodos mediastínicos aumentados de tamaño. Corazón de tamaño aumentado. Hernia hiatal Imágenes hipodensas renales bilaterales, una a derecha mide 3, 5 cm en su diámetro mayor y dos a izquierda de 2, 9 y 2,8 cm.
IMPRESIÓN: Escasas densidades reticulares pulmonares bilaterales con elementos de fibrosis. Nódulo pulmonar subsólido de naturaleza indeterminada en el lóbulo inferior izquierdo Extensa ateromatosis aortica y coronaria. Aumento de calibre de arteria pulmonar. Hernia hiatal Probables quistes renales bilaterales.